Informe de TC de tórax
Hallazgos: Árbol traqueo-bronquial principal permeable. Pulmones sin focos de condensación. Cambios post-actínicos en el lóbulo superior izquierdo, caracterizados por vidrio esmerilado, bronquiolectasias por tracción y pérdida de volumen. Se asocia a aumento de atenuación del tejido celular subcutáneo de la región mamaria ipsilateral, hallazgo que puede estar en contexto de cambios post-quirúrgicos y/o post-actínicos. No se identifican lesiones nodulares captadoras de contrastes ni adenopatías axilares observadas en el examen previo. Se observan dos pequeños nódulo de 2 y 1 mm en el lóbulo medio (imagen 153) y en el segmento apical del lóbulo superior derecho (imagen 35) respectivamente, de carácter inespecífico. Leve cantidad de líquido pericárdico. No se aprecia derrame pleural. Corazón de tamaño normal. Grandes vasos mediastínicos de trayecto y calibre normales. Como variante anatómica destaca origen bovino de la arteria subclavia izquierda. No se observan linfonodos mediastínicos aumentados de tamaño. Esqueleto torácico sin lesiones traumáticas ni infiltrativas evidentes.
Impresión: Cambios postquirúrgicos y post actínicos en región mamaria y en segmento apicoposterior del lóbulo superior izquierdo. Pequeños nódulos pulmonares derechos, inespecíficos.